INFORME DE TC DE TÓRAX

ANTECEDENTES CLÍNICOS:
Paciente con daño pulmonar y diagnóstico sobreagregado covid + (11 de septiembre de 2020). Evaluar progresión. Se dispone de tomografía del 28 de agosto de 2020 para comparar.

HALLAZGOS:
Adecuada opacificación de la arteria pulmonar y sus ramas principales, no identificando defectos de llene sugerentes de tromboembolismo pulmonar. Dilatación del tronco de la arteria pulmonar, que alcanza los 38 mm. Corazón con relación VD / VI menor de 1. Vía aérea central principal permeable. Nódulo pulmonar adosado a la cisura menor en lóbulo medio de 12 mm (imagen 102) y otro de 6 mm en segmento basal anteromedial del lóbulo inferior izquierdo, sin cambios. En lóbulos inferiores han aparecido nuevas opacidades en vidrio esmerilado que antes no eran visibles, siendo este compromiso mayor en los segmentos basales y con cierto predominio periférico. Las opacidades en vidrio esmerilado de ambos lóbulos superiores y en zonas medias muestran la aumento de densidad y similar extensión. Disminución del volumen pulmonar y numerosas bronquiectasias y bronquiolectasias por tracción que no han variado significativamente. No se observa panal. Elementos de sutura en pulmón derecho. Quiste aéreo de 17 mm izquierdo, sin cambios. Pericardio sin derrame. No se observa derrame pleural. Calcificación pleural derecha, inespecífica. Aorta torácica de calibre conservado. Adenopatías hiliares bilaterales de hasta 12 mm y una paratraqueal superior derecha de 10 mm. Esqueleto torácico sin lesiones infiltrativas. Secuelas consolidadas de fracturas costales derechas.

IMPRESIÓN:
Estudio negativo para tromboembolismo pulmonar. Enfermedad pulmonar intersticial difusa conocida, con patrón de neumonitis por hipersensibilidad crónica con elementos de fibrosis. Respecto a estudio previo en lóbulos inferiores han aparecido nuevas opacidades en vidrio esmerilado de predominio basal y periférico, sugerentes de sobre infección. El compromiso pulmonar por vidrio esmerilado en lóbulos superiores y zonas medias presenta leve aumento en densidad y similar extensión. Nódulos pulmonares, indeterminados. Dilatación del tronco de la arteria pulmonar que sugiere hipertensión pulmonar.